Tomografía computada de tórax
Hallazgos: Tráquea y bronquios fuentes permeables. Extenso derrame pleural derecho, con densidad de agua, sin alteraciones de la superficie pleural, que determina atelectasia prácticamente completa del pulmón ipsilateral, eversión diafragmática y desplazamiento de las estructuras del mediastino hacia la izquierda. Campo pulmonar izquierdo sin condensaciones ni nódulos sospechosos, con algunos fenómenos atelectásicos basales. No se observa derrame pleural a izquierda ni neumotórax. Grandes vasos mediastínicos permeables. Cámaras cardiacas de tamaño normal. Linfonodos mediastínicos de tamaño normal. Esqueleto torácico sin lesiones destructivas.
Impresión: Derrame pleural derecho masivo, asociado a atelectasia global del pulmón ipsilateral.